TC de tórax

Descripción de hallazgos:
Examen: TOMOGRAFIA COMPUTADA DE TORAX Se compara con Tac previo del 6 /09/2010 Han disminuido las opacidades en vidrio esmerilado. Los pulmones se observan discretamente mas insuflados. Persiste el compromiso reticular de distribución predominantemente cortical en ambos pulmones, con bronquiectasias por tracción , lo que sugiere fibrosis. No se observa panalización. No se observa foco de condensación. Pequeños nodulos pulmonares bilaterales, sin cambios con respecto a control previo. El árbol traqueo bronquial principal se observa permeable. Cámara cardiaca de tamaño normal. Calcificaciones parietales aórticas y en arterias coronarias. Linfonodos en mediastino medio discretamente aumentado de tamaño, sin cambios con respecto a tomografía previa.

Impresión:
Pequeños nodulos pulmonares de naturaleza indeterminada estables en tamaño.